TC de tórax

Hallazgos:
Árbol tráqueo bronquial principal permeable. Pulmones sin focos de condensación. No observo nódulos pulmonares sospechosos. No se observa derrame pleural. Corazón de tamaño normal. Pericardio sin alteraciones. Grandes vasos mediastínicos de calibre y trayecto conservados. No observo linfonodos mediastínicos aumentados de tamaño. Nódulo hipodenso tiroideo derecho de 8 mm. Esqueleto torácico sin lesiones traumáticas ni infiltrativas evidentes. Nódulos calcificados y clips quirúrgicos en región mamaria izquierda. En el segmento IV A se observa una lesión de aspecto quístico de 29 mm.

Impresión:
Examen sin evidencias de diseminación intra torácica de primario conocido. Pequeño nódulo tiroideo derecho. Lesión focal hepática de aspecto quístico.